Tomografía computada de tórax

Descripción de hallazgos:
Árbol tráqueo-bronquial principal permeable. Grandes vasos mediastínicos de trayecto y calibre normal. La arteria pulmonar mide 28 mm a nivel de la bifurcación. Pulmones bien insuflados, sin imágenes de condensación. Se observan nódulos en los siguientes segmentos: Anterior del LSD: 2 mm Posterior del LSD: 5 mm (vidrio esmerilado) Superior del LII: nódulo de 7 mm y opacidad nodular en vidrio esmerilado de 7 mm. Basal del LII: 2 mm. No se observa derrame pleural. No se observa linfonodos mediastínicos aumentados de tamaño. Corazón de tamaño normal.

Impresión:
Nódulos pulmonares de naturaleza indeterminada.